TC de tórax

Descripción de hallazgos:
Examen técnicamente adecuado, con buena opacificación de la arteria pulmonar y sus ramas. No se observa defectos de lleno en el árbol arterial pulmonar compatibles con trombos. El tronco de la arteria pulmonar mide 20 mm. Cámaras cardíacas de tamaño conservado, con relación VD/VI < 1. No se observa derrame pericárdico. Vía aérea principal permeable. Traqueostomía, bien posicionada, con secreciones hacia proximal en la tráquea. Derrame pleural bilateral leve, de similar magnitud que en estudio previo, de predominio a izquierda. Atelectasias subsegmentarias de los lóbulos inferiores, de predominio izquierdo, de menor cuantía que en estudio previo. No se observa neumotórax. Se han hecho evidente algunos nódulos centrolobulillares periféricos en el segmento apicoposterior de lóbulo superior izquierdo. Catéter venoso central derecho, con extremo distal en la vena braquiocefálica derecha. No se identifica adenopatías mediastínicas. Sonda enteral avanzada a abdomen. Nódulo con densidad líquido bien delimitado paravertebral izquierdo a la altura de T9, mide 32 mm, no ha variado respecto a estudio previo y otra similar más pequeña a derecha, también sin cambios. Esqueleto torácico sin lesiones infiltrativas. Nódulos tiroideos bilaterales, sin cambios.

Impresión:
Examen sin evidencia de tromboembolismo pulmonar. Derrame pleural bilateral leve, mayor a izquierda, de similar magnitud que en estudio previo. Disminución significativa de las atelectasias bilaterales. Foco de bronquiolitis en el lóbulo superior izquierdo, puede ser de origen inflamatorio - infeccioso o aspirativo. Resto del estudio sin cambios.